Tomografía computada de tórax
Hallazgos: Arbol traqueobronquial permeable. Los nódulos pulmonares y opacidades nodulares subpleurales visibles en exámenes anteriores desde agosto de 2008 no han variado en su morfología, tamaño ni densidad. No han aparecido otros nódulos pulmonares. Imágenes aisladas de enfisema centroacinar, En el mediastino los grandes vasos tienen una configuración y calibre conservado. Escasas placas calcificadas en las paredes aorticas. Corazón de tamaño normal.
Impresión: Control de nódulos pulmonares, sin cambios en dos años de control. No se observa signos sugerentes de LAM.